INFORME DE TC DE TÓRAX
DESCRIPCIÓN DE HALLAZGOS: Obs TEP, sepsis severa foco urinario. Hallazgos. Artefacto de movimiento cardíaco respiratorio, que degrada la calidad de imagen. Adecuado contraste de arteria pulmonar y ramas principales, sin identificarse defectos de llene compatible con trombos. Tronco arterial pulmonar de calibre conservado, mide 30 mm. Cámaras cardíacas de tamaño normal, con una relación VD/VI menor de 1. No se observa derrame pericárdico. Aorta torácica de calibre normal. Linfonodos mediastínicos menores de 10 mm. Derrame pleural laminar bilateral. Vía aérea principal permeable. Bronquio accesorio desde el bronquio fuente derecho. Atelectasias parciales de los lóbulos inferiores. Engrosamiento septal bilateral asociado a algunas opacidades en vidrio esmerilado bilaterales de predominio central. Nódulo parcialmente calcificado de 8 mm en el segmento apical del lóbulo superior derecho. Esqueleto torácico sin lesiones destructivas.
IMPRESIÓN: Sin evidencias de tromboembolismo pulmonar. Signos de edema pulmonar. Atelectasias de los lóbulos inferiores.